HALLAZGOS:
Tráquea y bronquios principales permeables. Leve enfisema pulmonar. Aumento de densidad en “vidrio esmerilado” focal en el lóbulo superior derecho, en el límite entre los segmentos anterior y posterior. Leve derrame pleural bilateral. Condensación en el lóbulo inferior izquierdo con broncograma aéreo, sin evidencias de necrosis. Leve derrame pleural bilateral. No se observan nódulos pulmonares ni engrosamiento septal. Grandes vasos de configuración y calibre conservado. Ateromatosis aórtica y de arterias coronarias. Corazón prominente especialmente las cavidades derechas.

IMPRESIÓN:
Leve derrame pleural bilateral. Foco de condensación en el lóbulo inferior izquierdo y opacidad en vidrio esmerilado en el lóbulo superior derecho, más probablemente de origen infeccioso. Ateromatosis aórtica y de arterias coronarias. Corazón aumentado de tamaño.